Informe de TC de tórax
Descripción de hallazgos: Vía aérea central permeable. Algunas secreciones en el lumen de la tráquea. No se observa focos de condensación. Atelectasias en banda bilaterales de predominio basal y atelectasia parcial del lóbulo superior derecho, con imágenes densas en el lumen bronquial segmentario de dicho lóbulo. Quiste pulmonar de 10 mm en el segmento superior del lóbulo inferior derecho, inespecífico. No se identifica nódulos pulmonares sospechosos. Derrame pleural laminar izquierdo. Grandes vasos mediastínicos permeables y de calibre conservado. Escasas placas de ateroma parietales calcificadas aórticas y en troncos supraaórticos. Corazón de tamaño normal. No se observa derrame pericárdico. Linfonodos mediastínicos de tamaño normal, algunos con calcificaciones. No se observa adenopatías axilares. Nódulo hipodenso en el lóbulo tiroideo izquierdo de 18 mm. Marcapasos en región pectoral izquierda con electrodos con extremos en aurícula y ventrículo derechos. Esqueleto torácico sin lesiones destructivas. Foco esclerótico en el cuarto arco costal anterior izquierdo, posiblemente foco de enostosis.